Antecedentes:
Tumor uterino. No se cuenta con exámenes previos.

Hallazgos:
Vía aérea principal permeable. No se observa focos de condensación ni nódulos pulmonares mayores de 5 mm. Pequeños nódulos calcificados en el lóbulo superior derecho, benignos, de morfología alargada, impresionan en el lumen bronquiolar. Patrón de atenuación en mosaico pulmonar bilateral, con algunas áreas hipodensas en lóbulo medio y lóbulo superior derecho, con menor número de estructuras vasculares, que se acentúan en espiración. No se observa derrame pleural. Grandes vasos mediastínicos permeables. Aumento de calibre del tronco arterial pulmonar de 32 mm. Calcificaciones parietales extensas aórticas y en el origen de los troncos supraaórticos. Corazón severamente aumentado de tamaño, por marcado crecimiento de las aurículas, especialmente de la izquierda. Prótesis valvular mitral. No se observa derrame pericárdico. Calcificaciones en arterias coronarias. No se observa adenopatías mediastínicas. Hernia hiatal por deslizamiento. Electrodos epicárdicos. Alambres de esternotomía. No se observa lesiones óseas infiltrativas. Muy pequeños nódulos hipodensos tiroideos.

Impresión:
Sin evidencia de diseminación secundaria. Algunos signos de bronquiolitis constrictiva derecha. Cardiomegalia, por severa dilatación auricular izquierda. Dilatación del tronco arterial pulmonar. Hernia hiatal. Ateromatosis aortocoronaria.